Informe de TC de tórax

Descripción de hallazgos:
Tráquea y bronquios principales permeables. Pulmones bien insuflados, sin imágenes de condensación. Nódulos pulmonares sólidos bilaterales de hasta 6 mm. Los nódulos descritos no presentan cambios significativos. Nódulos pulmonares calcificados bilaterales de hasta 2 mm, benignos. No se observa nuevos nódulos. Cambios fibróticos focales en la periferia del lóbulo medio, sin variaciones. Enfisema centrolobulillar aislado. Superficies pleurales sin alteraciones. Corazón de tamaño normal. Pericardio sin alteraciones. Grandes vasos mediastínicos de trayecto y calibre normales. No se observa linfonodos mediastínicos mayores de 10 mm. Esqueleto torácico sin lesiones traumáticas ni destructivas.

Impresión diagnóstica:
Nódulos pulmonares bilaterales de naturaleza indeterminada, sin cambios respecto a estudio previo.